Hallazgos: Examen técnicamente adecuado, con buena opacificación de la arteria pulmonar y sus ramas. No se observan defectos de llene en el árbol arterial pulmonar compatibles con trombos. Tronco de la arteria pulmonar de 24 mm de diámetro. Cámaras cardiacas de tamaño conservado, con relación VD/VI < 1. Derrame pericárdico laminar. Grandes vasos mediastínicos sin alteraciones. Ateromatosis en aorta descendente. No se observan linfonodos mediastínicos aumentados de tamaño. Superficies pleurales sin alteraciones. Árbol traqueo-bronquial principal permeable. Múltiples focos de condensación y vidrio esmerilado, de distribución predominantemente periférica, en todos los lóbulos pulmonares, asociado a engrosamiento septal dando apariencia "en empedrado". Se observan algunas bandas subpleurales en los lóbulos inferiores. Espondilosis dorsal. Calcificaciones adyacentes a la cabeza pancreática, que puede estar en contexto de antecedente de pancreatitis aguda en el 2004.
Impresión diagnóstica: Examen sin evidencias de tromboembolismo pulmonar. Condensación y vidrio esmerilado multifocal, compatible con patrón típico para neumonía por COVID 19. Ateromatosis aórtica. Calcificaciones en la cabeza pancreática de aspecto secuelar.